TC de tórax

Descripción de hallazgos:
Se obtiene adecuada opacificación de arteria pulmonar y sus ramas principales. Calibre del tronco de arteria pulmonar conservado, mide 2,3 cm. No se observan defectos de llenado intraluminales sugerentes de trombo. Árbol traqueo bronquial principal permeable. Vasos mediastínicos de calibre y trayecto conservado. No se observa neumotórax. Foco de condensación en el segmento superior del lóbulo inferior derecho. Leve derrame pleural derecho. No se observan linfonodos mediastínicos aumentados de tamaño. Corazón de tamaño normal. Leve derrame pericardico. Aorta con algunas placas de ateroma calcificadas. Líquido libre perihepático.

Impresión diagnóstica:
Examen negativo para tromboembolismo pulmonar. Foco de condensación basal derecho. Leve derrame pleural derecho. Leve derrame pericardico Ascitis.